INFORME DE TC DE TÓRAX

DESCRIPCIÓN DE HALLAZGOS:
Vía aérea principal permeable. Se ha retirado el tubo traqueal. Escasas secreciones traqueales. Pulmones poco insuflados, sin nuevos focos de condensación. Resolución de las múltiples opacidades de relleno alveolar peribronquiales bilaterales, así como también del foco de condensación basal posterior izquierdo. También han resuelto las bandas atelectásicas de ambas bases pulmonares, persistiendo solo algunas en língula y lóbulo superior izquierdo. La lesión excavada del lóbulo superior izquierdo muestra significativa disminución de tamaño, la cual en control actual mide 15 mm en su eje axial mayor (versus 34 mm en examen previo) y presenta escaso contenido hipodenso en su espesor. Ya no se observa derrame pleural ni pericárdico significativo. Grandes vasos mediastínicos permeables y de calibre conservado. Corazón de tamaño normal. No se observa adenopatías mediastínicas ni hiliares. Llinfonodos axilares sin cambios. Línea venosa epicutánea izquierda, con extremo distal en vena cava superior. Se ha retirado el catéter yugular derecho y la sonda enteral. Las soluciones de continuidad del plano dermo-epidérmico en la pared torácica anterior y región axilar derecha muestran algunas áreas de engrosamiento del plano más superficial ¿cicatrización?. No se identifican colecciones en el espesor del tejido celular subcutáneo. Al comparar con examen previo se observan leve disminución de altura y esclerosis de la plataforma superior de los cuerpos vertebrales de T8 y T10.

IMPRESIÓN DIAGNÓSTICA:
Resolución de las múltiples opacidades de relleno alveolar, del foco condensación basal posterior izquierdo y del derrame pleural bilateral. Franca disminución de tamaño de la lesión cavitada en lóbulo superior izquierdo. Disminución de altura y esclerosis de la plataforma superior de 2 cuerpos vertebrales dorsales al comparar con estudio previo. Resto sin nuevos hallazgos relevantes.